DESCRIPCIÓN DE HALLAZGOS:
Tráquea y bronquios principales permeables. Pequeñas bulas aisladas a nivel del lóbulo medio y lóbulo inferior derecho. Nódulo de 4 mm subpleural basal posterior del lóbulo inferior derecho. Otro nódulo alargado se encuentra en el segmento lateral del lóbulo medio y mide 4 mm. Aorta torácica de calibre normal, sin evidencias de disección ni hematoma mural, hay moderada ateromatosis mixta que predomina en el arco y la porción descendente sin evidencias de placas ulceradas. La arteria pulmonar es de calibre normal y se encuentra permeable. No hay áreas de condensación pulmonar. Corazón de tamaño normal, aumento de tamaño en la aurícula izquierda. No hay evidencias de trombo intracavitario. Venas pulmonares permeables. No se demuestra lesiones en ventana ósea.

IMPRESIÓN DIAGNÓSTICA:
Examen sin evidencia de síndrome aórtico agudo, ni tromboembolismo pulmonar. Pequeñas bulas aisladas a derecha sin significado patológico. Pequeños nódulos pulmonares de aspecto indeterminado.